INFORME DE TC DE TÓRAX

HALLAZGOS:
Examen técnicamente adecuado, con buena opacificación de la arteria pulmonar y sus ramas. No se observan defectos de llene en el árbol arterial pulmonar compatibles con trombos. Tronco de la arteria pulmonar de 26 mm de diámetro. Cámaras cardiacas de tamaño conservado, con relación VD/VI < 1. Grandes vasos mediastínicos de trayecto calibre habitual. Ateromatosis cálcica de vasos supraaórticos y de la aorta. Pequeña imagen endoluminal hipodensa de 6 x 15 mm en relación con la pared anterolateral izquierda de la aorta torácica descendente supradiafragmática. Adenopatía paratraqueal inferior derecha de 12 mm y linfonodo subcarinal con calcificación gruesa central. Superficies pleurales y pericardio sin alteraciones. Árbol traqueo-bronquial principal permeable. Extensas opacidades en vidrio esmerilado con algunas áreas de tenue engrosamiento septal y aspecto "en empedrado" que predominan hacia la periferia y las bases, y comprometen todos los lóbulos pulmonares. Se asocian a pequeños focos de condensación subpleurales en el segmento posterior del lóbulo superior derecho, superiores y basales posteriores los lóbulos inferiores. Discreta disminución de volumen de los lóbulos inferiores, con ascenso de la cúpula frénica izquierda. Enfisema centroacinar y paraseptal bilateral, de predominio derecho. Esqueleto torácico sin lesiones.

IMPRESIÓN:
Examen sin evidencias de tromboembolismo pulmonar. Hallazgos altamente sugerentes de neumonía por COVID 19. Enfisema pulmonar. Pequeña imagen hipodensa luminal en la aorta torácica descendente, que puede corresponder a pequeño trombo, parece menor probable placa ateromatosa irregular. Adenopatía mediastínica derecha. Ateromatosis aórtica y de vasos supraaórticos.